INFORME DE TC DE TÓRAX
HALLAZGOS: Tráquea y bronquios principales permeables. La vascularización pulmonar es prominente. Engrosamiento de paredes bronquiales en las regiones centrales, sugerente de edema. No se observan nódulos pulmonares. Corazón difusamente aumentado de tamaño. Ateromatosis aórtica. Dilatación de aorta ascendente con un diámetro máximo de 4.6 cm. La aorta descendente mide 3.2 cm. Calcificación de arterias coronarias en relación al anillo valvular mitral. Linfonodos hiliares y mediastínicos de tamaño normal. Mastectomía derecha. No se observan lesiones óseas.
IMPRESIÓN: Cambios post quirúrgicos en la región mamaria derecha. Cardiomegalia. Ateromatosis aórtica y de arterias coronarias. Dilatación de aorta ascendente. Hallazgos compatibles con edema pulmonar intersticial.